TC de tórax
Descripción de hallazgos: Árbol tráqueo-bronquial principal permeable. Pulmones sin imágenes de condensación. Persisten al menos cuatro granulomas pulmonares calcificados izquierdos, el mayor de ellos mide 11 mm en el segmento basal posterior del LII, sin cambios respecto al examen previo. No han aparecido nódulos sospechosos. La atelectasia cicatricial del segmento posterior del lóbulo superior derecho y de los segmentos superior y basal posterior del LII se han mantenido sin cambios. Tenues focos de vidrio esmerilado basal izquierdo, peribroncovasculares. Enfisema centrolobulillar bilateral. No se observa derrame pleural. Los linfonodos mediastínicos calcificados, sin cambios. Corazón de tamaño normal. Placas de ateroma aortico -coronarias, algunas de superficie ulcerada en aorta descendente. Calcificaciones válvula aórtica y anillo mitral. Tronco de arteria pulmonar mide 31 mm. Esqueleto óseo sin lesiones de aspecto agresivo. En el polo inferior del riñón izquierdo se observa una imagen hipodensa exofítica de 50 mm con 30 UH.
Impresión diagnóstica: Atelectasias cicatriciales, granulomas pulmonares y adenopatías calcificadas sugerentes de secuelas de TBC, sin cambios. Tenues focos de vidrio esmerilado basal izquierdo de probable origen inflamatorio - infeccioso. Ateromatosis aórtico-coronaria, con placas de aspecto vulnerable en aorta descendente. Dilatación de arteria pulmonar. Nódulo renal izquierdo de naturaleza indeterminada.